Informe de TC de tórax

Descripción de hallazgos:
Se obtiene contraste adecuado de la arteria pulmonar y sus ramas. El tronco de la arteria pulmonar se observa de calibre en rangos normales (2.5 cm). En la rama segmentaria basal lateral del lóbulo inferior derecho se observa defecto de llene compatible con trombo. Imágenes de enfisema centroacinar y paraseptal. Además de las imágenes de enfisema se observan algunas formaciones quísticas de paredes finas en ambos pulmones. Finas bandas lineales de aspecto residual en los lóbulos inferiores. Cámaras cardíacas de tamaño normal. Relación ventrículo derecho - ventrículo izquierdo dentro de rangos normales.